Tomografía computada de tórax

Hallazgos:
Traquea y bronquios principales permeables y de calibre normal. En el parénquima pulmonar no se observan nódulos, focos de condensación ni signo de compromiso intersticial. Superficies pleurales normales. Grandes vasos de configuración y calibre conservado. Corazón de tamaño normal. No se observan linfonodos hiliares o mediastínicos aumentados de tamaño. Glándulas suprarrenales sin alteraciones.

Impresión diagnóstica:
Examen sin hallazgos sugerentes de diseminación secundaria intra torácica.